TOMOGRAFÍA COMPUTADA DE TÓRAX
HALLAZGOS: Vía aérea principal permeable. No se identifica imágenes de condensación ni nódulos sospechosos. Finas bandas atelectásicas bibasales. Superficies pleurales y pericardio sin alteraciones. Corazón de tamaño normal. Grandes vasos mediastínicos de calibre y trayecto habitual. No se identifica linfonodos mediastínicos mayores de 10 mm. Esqueleto torácico sin lesiones agresivas.
IMPRESIÓN: Examen sin hallazgos de significado patológico.